Tomografía computada de tórax

Descripción de hallazgos:
Árbol traqueo bronquial principal permeable. Pulmones sin imágenes de condensación. No se observan nódulos pulmonares de aspecto sospechoso. Trazas de enfisema centrolobulillar. Superficies pleurales y pericardio sin alteraciones. Corazón de tamaño normal. Grandes vasos mediastínicos de trayecto y calibre conservado. Placa ateromatosa hipodensa en arteria subclavia izquierda y finas placas calcificadas en arco aórtico. No se identifican linfonodos mediastínicos ni hiliares. Mayores de 10 mm. Pequeñas imágenes hipodensas inespecíficas vertebrales y costales, no presentan cambios con respecto a estudio previo.

Impresión:
Ateromatosis aórtica y de vasos supraórticos. Imágenes hipodensas vertebrales y costales, sin cambios.